TC DE TÓRAX
HALLAZGOS: Árbol traqueo-bronquial principal permeable. Múltiples focos de vidrio esmerilado, que comprometen todos los lóbulos pulmonares, asociado a focos de condensación en el segmento posterior del lóbulo superior derecho y en segmentos basales posteriores de ambos lóbulos inferiores. Estos hallazgos se distribuyen predominantemente hacia la periferia. Superficies pleurales y pericardio sin alteraciones. Corazón de tamaño normal. Grandes vasos mediastínicos de trayecto y calibre normales. No se observan linfonodos mediastínicos mayores de 10 mm. Esqueleto torácico sin lesiones de aspecto agresivo.
IMPRESIÓN: Hallazgos altamente sugerentes de neumonía por COVID 19.